TC de tórax

Hallazgos:
Tráquea y bronquios fuentes de calibre conservado, permeables No se observan linfonodos mediastínicos, hiliares ni axilares aumentados de tamaño. Corazón de tamaño normal. Grandes vasos mediastínicos de aspecto tomográfico normal. Volúmenes pulmonares conservados. Tenues opacidades en vidrio esmerilado, parcheadas bilaterales, asociado a opacidades centrolobulillares con imágenes en árbol en brote, predominantes en lobulos inferiores y lobulo medio. Nódulo de 8 mm de diámetro en el segmento basal anteromedial del lobulo inferior izquierdo.

Impresión:
Los hallazgos descritos en el parénquima pulmonar impresionan estar en el contexto de un cuadro infeccioso multifocal. Nódulo pulmonar de naturaleza indeterminada.